Tomografía computada de tórax
Descripción de hallazgos: No se observan flaps de disección, hematomas intramurales ni úlceras penetrantes. La aorta en su segmento ascendente mide 32 mm y en su segmento descendente mide 26 mm. El tronco de la arteria pulmonar mide 27 mm. No se observan defectos de llene sugerentes de trombos. Árbol traqueo-bronquial principal permeable. Tubo endotraqueal ubicado a 37 mm de la carina. Foco de condensación basal izquierdo asociado a importante disminución de volumen del lóbulo inferior izquierdo, y segmentaria del lóbulo inferior derecho y língula. Imágenes parcheadas en vidrio esmerilado del lóbulo superior izquierdo. Superficies pleurales y pericardio sin alteraciones. Corazón de tamaño normal. No se observan linfonodos mediastínicos aumentados de tamaño. Esqueleto torácico sin lesiones traumáticas ni infiltrativas evidentes.
Impresión diagnóstica: Focos de condensación atelectásicos basales bilaterales, mayor a izquierda con importante disminución del volumen del LII.. Imágenes parcheadas en vidrio esmerilado del lóbulo superior izquierdo, que pueden estar en contexto inflamatorio infeccioso.